TC de tórax

Hallazgos:
Árbol traqueo bronquial principal permeable. Engrosamiento difuso de las paredes bronquiales. Trazas de enfisema centroacinar. No se observan imágenes de condensación. Focos pequeños de opacidad en vidrio esmerilado peribroncovasculares en segmento basal posterior y lateral de lóbulo inferior izquierdo y en língula. Nódulos pulmonares bilaterales, de contornos bien definidos menores de 5 mm. Atelectasias subsegmentarias bibasales. No se observa derrame pleural. Pericardio fino. Grandes vasos mediastínicos de trayecto habitual. Tronco de arteria pulmonar mide 31 mm de diámetro. Ateromatosis calcificada aortocoronaria. Linfonodos mediastínicos de tamaño normal. Linfonodo retrotraqueal de 9 mm. No se observa lesiones de aspecto infiltrativo en esqueleto torácico. Espondilosis dorsal.

Impresión:
Pequeños focos de vidrio esmerilado pulmonares izquierdos, que pudieran ser de origen inflamatorio. Ateromatosis aortocoronaria.